Informe de TC de tórax
Hallazgos: Vía aérea principal permeable. No se observan focos de condensación. Nódulo pulmonar sólido de 5 mm en el segmento lateral del lóbulo medio (imagen 155), nódulo pulmonar sólido de 4 mm en el segmento basal posterior de lóbulo inferior derecho (imagen 142). Nódulo pulmonar sólido de 4 mm en el segmento posterior del lóbulo superior derecho (imagen 127). Nódulo en vidrio esmerilado de 5 mm en el segmento apicoposterior del lóbulo superior izquierdo (imagen 71), todos sin cambios respecto a estudio previo, no han aparecido nuevos nódulos. Escasos nódulos centrolobulillares en el segmento apical del lóbulo superior derecho. Superficies pleurales y pericardio sin alteraciones. Corazón de tamaño normal. Grandes vasos mediastínicos de calibre y trayecto conservado. No se observan linfonodos mediastínicos ni hiliares aumentados de tamaño. Nódulo mamario ovalado de 12 mm a derecha y 13 mm a izquierda. Tiroides aumentada de tamaño con nódulo hipodenso en el lóbulo derecho. Esqueleto torácico sin lesiones traumáticas o infiltrativas. Espondilosis dorsal. Costillas cervicales bilaterales.
Impresión: Nódulos pulmonares bilaterales inespecíficos, sin cambios.. Bocio difuso con nódulo tiroideo derecho. Nódulos mamarios bilaterales.